Informe de TC de tórax

Hallazgos:
Árbol tráqueo-bronquial principal permeable. Grandes vasos mediastínicos de trayecto y calibre normal. Placas ateromatosas calcificadas en arco aórtico y aorta torácica descendente. Pulmones bien insuflados, sin imágenes de condensación ni nódulos. Banda atelectásica subsegmentaria en el lóbulo superior derecho. No se observa derrame pleural. No se observa linfonodos mediastínicos aumentados de tamaño. Corazón de tamaño normal. Signos de fractura del arco anterior de la quinta costilla derecha.

Impresión diagnóstica:
Banda atelectásica subsegmentaria. Ateromatosis cálcica de la aorta torácica. Fractura del arco anterior de la quinta costilla derecha.